Descripción de hallazgos: Árbol traqueo-bronquial principal permeable. No se observa focos de condensación ni nódulos. Corazón de tamaño normal. No se observa linfonodos mediastínicos mayores a 10 mm. Grandes vasos mediastínicos de calibre y tamaño conservados. No se observa lesiones óseas traumáticas ni infiltrativas en esqueleto torácico. Nódulo tiroideo de 9 mm de diámetro en lóbulo tiroideo derecho.
Impresión: Nódulo tiroideo derecho. Estudio Tomográfico sin evidencia de diseminación torácica.